Hallazgos: Árbol traqueo-bronquial principal permeable. Engrosamiento bronquial. Ha disminuido la opacidades en vidrio esmerilado de la regiones superiores al comparar con estudio anterior. La extensión de estas es menor. Las asas opacidad del lóbulo superior e inferior izquierdo han evolucionado focos de relleno alveolar peribronquial de menor extensión. Las opacidades en vidrio esmerilado del lóbulo inferior derecho han evolucionado a franca condensación de distribución peribronquial con leve dilatación bronquial asociada, Derrame pleural bilateral leve, sin cambios significativos. Pericardio sin alteraciones. Corazón de tamaño normal. Ateromatosis aórtica. Grandes vasos mediastínicos de trayecto y calibre normales. No se observan linfonodos mediastínicos aumentados de tamaño. Esqueleto torácico sin lesiones traumáticas ni infiltrativas evidentes. Catéter venoso yugular derecho con extremo en aurícula derecha.
Impresión: Disminución de la extensión de los focos en vidrio esmerilado con evolución a condensación, particularmente en el LID. Derrame pleural bilateral leve, sin cambios. Ateromatosis aórtica.